DESCRIPCIÓN DE HALLAZGOS:
Árbol tráqueo-bronquial principal permeable. Grandes vasos mediastínicos de trayecto y calibre normal. Calcificaciones parietales aórticas marginales. Pulmones regularmente insuflados. Atelectasia de ambos lóbulos inferiores asociado a moderado derrame pleural bilateral. No se observa linfonodos mediastínicos aumentados de tamaño. Corazón aumentado de tamaño Catéter venoso con extremo distal en vena cava superior. Sonda esofágica con su extremo distal acodado en tercio distal del esófago. Cambios degenerativos en columna dorsal.

IMPRESIÓN DIAGNÓSTICA:
Derrame pleural bilateral asociado a atelectasia pasiva de lóbulos inferiores. Cardiomegalia. Sonda esofágica acodada en esófago distal.